TC de tórax

Hallazgos:
Árbol traqueo bronquial principal permeable. Alteración pulmonar difusa caracterizada por opacidad extenso en vidrio esmerilado de predominio basal, bronquiectasias - bronquiolectasias por tracción , quistes de pared fina, y algunas calcificaciones. las alteraciones deben distribución preferente basal y periférica. No se observan nódulos pulmonares mayores de 5 mm ni focos de condensación. Sin derrame pleural ni engrosamientos pleurales. Aorta de calibre normal. El tronco de la arteria pulmonar mide 32 mm. Corazón de tamaño normal, sin derrame pericárdico. Adenopatía paratraqueal inferior derecha, subaórtica y subcarinal de hasta 11 mm. Esqueleto óseo disminuido de densidad en forma difusa, sin lesiones de aspecto agresivo.

Impresión:
Enfermedad pulmonar difusa con elementos de fibrosis, patrón no consistente con UIP. Signos de hipertensión pulmonar.